TC de tórax
Hallazgos: Examen limitado por artefacto de movimiento respiratorio y adquisición en espiración. Tráquea y bronquios permeables. Ascenso diafragmático de la cúpula derecha. Atelectasia parcial de los lóbulos inferiores. Imágenes quísticas pulmonares subpleurales en el segmento lateral del lóbulo medio, que pueden corresponder a área de fibrosis focal o de enfisema. Leve derrame pleura bilateral. Corazón de tamaño normal. Grandes vasos mediastínicos permeables y de calibre normal. No se identifica adenopatías en el mediastino. Pequeña hernia hiatal. Sonda enteral con extremo distal insinuado en estómago. Catéter yugular derecho con extremo distal en vena braquiocefálica derecha. No se identifica lesiones óseas destructivas. Nódulo espiculado mamario derecho de aproximadamente 20 mm.
Impresión: Leve derrame pleural bilateral. Atelectasias bibasales. Nódulo mamario derecho. Pequeña hernia hiatal.